TC de tórax
Hallazgos: Árbol traqueo-bronquial principal permeable. Escasas secreciones mucosas en tráquea. Atelectasias subsegmentarias de ambos lóbulos inferiores, del lóbulo medio y de la língula. Fenómenos hipoventilatorios bibasales. No se identifican imágenes de condensación. Nódulos pulmonares sólidos bilaterales, de 5 mm en el segmento apical del lóbulo inferior derecho (imagen 181) y otros dos nódulos en el lóbulo inferior izquierdo de hasta 8 mm (imagen 210 y 205). Superficies pleurales y pericardio sin alteraciones. Corazón de tamaño normal. Grandes vasos mediastínicos de trayecto y calibre normales. Placas de ateroma calcificadas en aorta torácica. Adenopatías mediastínicas de hasta 11 mm, en ubicación prevascular, paraaórticos y subcarinal algunos de ellos parcialmente calcificados. También se observan adenopatías hiliares bilaterales. Esqueleto torácico sin lesiones evidentes.
Impresión diagnóstica: Nódulos pulmonares sólidos bilaterales, de naturaleza indeterminada. Adenopatías mediastínicas e hiliares, inespecíficas.